Tomografía computada de tórax
Hallazgos: Vía aérea principal permeable. Traqueostomía, bien situada. Focos de condensación bilaterales multifocales, que han disminuido de tamaño en forma significativa prácticamente en todos los lóbulos, excepto condensación casi completa del lóbulo inferior derecho. No se observa derrame pleural. Arco aórtico con aneurisma sacular de 18 mm conocido, sin cambios. El resto de los vasos mediastínicos sin alteraciones. Catéter venoso yugular derecho con extremo distal en vena cava superior. Corazón de tamaño normal, no se observa derrame pericárdico. Linfonodos mediastínicos de tamaño normal. No han aparecido lesiones óseas de aspecto agresivo. Acuñamiento anterior del cuerpo vertebral de T7, T8 y acuñamiento posterior del cuerpo vertebral de T11, con osteocondrosis multisegmentaria del segmento torácico, sugerentes de enfermedad de Scheuermann, conocidos, sin cambios. Sonda de alimentación con extremo distal a nivel infradiafragmático. Sobredistensión vesicular.
Impresión: Disminución de los focos de condensación bilaterales, salvo aumento en el lóbulo inferior derecho. El resto del estudio sin nuevos hallazgos.